INFORME DE TC DE TÓRAX

HALLAZGOS:
Tráquea y bronquios permeables. Cambios cicatriciales en el segmento apical del lóbulo superior derecho, asociado a bronquiectasias. Escasas bronquiectasias periféricas en el lóbulo inferior izquierdo. No se observan focos de condensación. No se observan nódulos sospechoso. Superficies pleurales normales, sin derrame. Grandes vasos del mediastino de trayecto y calibre normal. Corazón de tamaño normal. Pericardio sin alteraciones. Linfonodos hiliares y mediastínicos de tamaño normal.

IMPRESIÓN DIAGNÓSTICA:
Cambios cicatriciales en el lóbulo superior derecho, asociado a bronquiectasias. Escasas bronquiectasias basales izquierdas.